TOMOGRAFÍA COMPUTADA DE TÓRAX

HALLAZGOS:
Pequeños nódulos pulmonares calcificados, no mayores de 3 mm de diámetro en el segmento ápico posterior del lóbulo superior izquierdo, segmento anterior del lóbulo superior derecho y segmento superior del lóbulo inferior derecho. Nódulo de 3 mm en el segmento superior del lobulo inferior izquierdo. Nódulo subpleural de 3 mm en el segmento superior del lobulo inferior derecho. Árbol tráqueo-bronquial principal permeable. Estructuras vasculares mediastínicas sin alteraciones, salvo una placa ateromatosa calcificada aislada en el arco aórtico y en el tronco arterial braquiocefálico derecho. No se observa linfonodos mediastínicos aumentados de tamaño. Cámaras cardíacas de tamaño normal.